TC de tórax

Descripción de hallazgos:
No se identifican defectos de llene endoluminales compatibles con trombos en arteria pulmonar y sus ramas. Arteria pulmonar de calibre normal, mide 30 mm de diámetro máximo. La relación ventrículo derecho - ventrículo izquierdo es menor a 1 y no se observa desviación del septum interventricular hacia la izquierda. Aorta torácica y troncos arteriales supraaórticos de calibre normal, permeables. Corazón de tamaño normal, sin derrame pericárdico. Árbol tráqueo-bronquial principal permeable. Focos de condensación en los segmentos basal lateral y basal posterior del lóbulo inferior derecho. Atelectasia subsegmentaria en lóbulo medio derecho. No se observa neumotórax. Derrame pleural leve a derecha. No se observa linfonodos mediastínicos mayores a 10 mm.

Impresión:
Focos de condensación basales derechos. Derrame pleural leve a derecha